TC de tórax
Descripción de hallazgos: Válvula aórtica tricúspide. Diámetro de la raíz aórtica: Anillo 26 Senos 35 Unión seno tubular 30. Aorta ascendente tubular 31 mm. Arco aórtico de calibre normal con origen convencional de los troncos supraaórticos. Estenosis proximal por placa no calcificada, que disminuye el calibre del lumen en un 70 % en arteria subclavia izquierda proximal al origen de la arteria vertebral izquierda. Ateromatosis calcificada de aorta, subclavia izquierda, carótida común izquierda y tronco braquiocefálico. Buena opacificación de la arteria pulmonar y sus ramas. No se observan defectos de llene en las ramas de la arteria pulmonar compatibles con trombos. El tronco de la arteria pulmonar mide 25 mm. Corazón de tamaño conservado, con relación VD/VI < 1. Calcificación de arteria coronaria descendente anterior. No se observan linfonodos mediastínicos mayores de 10 mm. Superficies pleurales y pericardio sin alteraciones. Tráquea y bronquios principales permeables. Pulmones bien insuflados, sin imágenes de condensación. Cambios de aspecto cicatricial en ápices. Opacidades centrolobulillares bilaterales en vidrio esmerilado de predominio en lóbulos superiores y enfisema paraseptal aislado. Lesión ósea esclerótica en apófisis transversa de vértebra T-10. Sin lesiones óseas traumáticas ni destructivas.
Impresión: Examen negativo para síndrome aórtico agudo y tromboembolismo pulmonar. Ateromatosis aórtica, coronaria y de vasos supra-aórticos. Estenosis significativa de arteria subclavia izquierda. Bronquiolitis celular de predominio en lóbulos superiores.